Tomografía computada de tórax
Hallazgos: Árbol traqueo bronquial principal permeable. No se observa focos de condensación. Opacidades micronodulares en vidrio esmerilado centrolobulillares de predominio en lóbulos superiores, de menor magnitud que en tomografía previa, asociadas a signos de atrapamiento aéreo. Bandas parenquimatosas subpleurales en el lóbulo medio, sin cambios. Escaso enfisema centrolobulillar y paraseptal sin cambios. No se observa nódulos pulmonares mayores de 4 mm. Superficies pleurales y pericárdica sin alteraciones. De cantidad de líquido pericárdico. Corazón de tamaño normal. Grandes vasos mediastínicos de calibre conservado. Arteria subclavia derecha aberrante, como variante anatómica. Placas de ateroma hipodensas aórticas. No se observa linfonodos mediastínicos mayores de 10 mm de diámetro menor. Esqueleto torácico sin lesiones traumáticas ni destructivas evidentes. Pequeña hernia hiatal por deslizamiento. Posible colelitiasis.
Impresión diagnóstica: Opacidades centrolobulillares bilaterales de predominio en lóbulos superiores, de menor cuantía que en examen previo, posiblemente reflejando bronquiolitis respiratoria relacionada al tabaco. Enfisema pulmonar leve. Ateromatosis aórtica. Pequeña hernia hiatal.